Hallazgos:
Árbol tráqueo-bronquial principal permeable. Grandes vasos mediastínicos de trayecto y calibre normal. Pequeña placa ateromatosa en inicio del trayecto de la aorta descendente. Pulmones bien insuflados, sin imágenes de condensación. No se observan nódulos mayores de 4mm. No se observa derrame pleural. No se observan linfonodos mediastínicos aumentados de tamaño. Corazón de tamaño normal. No se observan signos de fibrosis pulmonar.

Impresión:
Examen sin hallazgos de fibrosis pulmonar en examen actual.